Informe de TC de tórax

Hallazgos:
Examen técnicamente adecuado, con buena opacificación de la arteria pulmonar y sus ramas. No se observa defectos de llene en el árbol arterial pulmonar compatibles con trombos. Tronco de la arteria pulmonar de 19 mm de diámetro. Cámaras cardiacas de tamaño conservado, con relación VD/VI < 1. Restantes vasos mediastínicos sin alteraciones. Burbujas de gas en el lumen de la vena yugular derecha, posiblemente por catéter previo. No se observa linfonodos mediastínicos aumentados de tamaño. Derrame pleural leve a derecha. No se observa derrame pleural a izquierda. Pericardio sin alteraciones. Árbol traqueo-bronquial principal permeable. Tubo traqueal insinuado en bronquio fuente izquierdo. Atelectasia parcial del lóbulo inferior derecho y atelectasias subsegmentarias basales izquierdas. Esqueleto torácico sin lesiones traumáticas ni infiltrativas evidentes. Catéter venoso central izquierdo con su extremo en vena cava superior.

Impresión diagnóstica:
Examen sin evidencias de tromboembolismo pulmonar. Derrame pleural a derecha de leve cuantía. Tubo traqueal en posición baja.